HALLAZGOS: Árbol traqueo-bronquial principal permeable Engrosamiento septal liso bilateral, mayor hacia los lóbulos inferiores. Densidad lineal atelectásica asociado nódulo calcificado en el segmento lateral del lóbulo medio, de aspecto residual. Otros pequeños nódulos calcificados bilaterales, benignos. Nódulos pulmonares de 4 mm en el lóbulo medio (imagen 183 y 197). Nódulos de 4 mm en segmento apical del lóbulo inferior derecho (imagen 205) y en el segmento basal lateral del mismo lóbulo (imagen 238). Nódulo subpleural de 4 mm en el segmento basal anteromedial del lóbulo inferior izquierdo (imagen 252). Imágenes aisladas de enfisema centrolobulillar. Moderado derrame pleural, mayor a derecha. No se observa derrame pericárdico. Corazón de tamaño normal. Calcificación de arterias coronarias. Grandes vasos mediastínicos de trayecto y calibre normales. Ateromatosis cálcica del arco aórtico y aorta descendente. No se observa linfonodos mediastínicos, aumentados de tamaño. Linfonodo calcificado hiliar derecho. Esqueleto torácico sin lesiones traumáticas ni destructivas.
IMPRESIÓN: Moderado derrame pleural bilateral, mayor a derecha. Signos de edema pulmonar. Nódulos pulmonares bilaterales de naturaleza indeterminada. Ateromatosis cálcica aórtica y coronaria.